Tomografía computada de tórax

Descripción de hallazgos:
Se observa excreción renal de contraste por estudio previo. Árbol tráqueo-bronquial principal permeable. Grandes vasos mediastínicos de trayecto normal. Aorta ascendente de 37 mm de diámetro. Aorta descendente de 31 mm de diámetro. Tronco arteria pulmonar de 27 de diámetro. Pulmones bien insuflados, sin imágenes de condensación ni nódulos. No se observa derrame pleural. No se observan linfonodos mediastínicos aumentados de tamaño. Corazón de tamaño normal. Placas calcificadas en aorta y coronarias.

Impresión:
Sin evidencias de diseminación torácica. Ateromatosis aorta y coronarias.